INFORME DE TC DE TÓRAX

HALLAZGOS:
Vía aérea principal permeable. Tubo traqueal con extremo distal a 26 mm de la carina. Atelectasia de lóbulo medio y lóbulo inferior derecho y parcial del lóbulo inferior izquierdo. No se observa condensaciones ni nódulos sospechosos. Leve derrame pleural izquierdo y moderado a derecha. Grandes vasos mediastínicos permeables, el tronco arterial pulmonar mide 33 mm. Dilatación de aorta ascendente hasta 49 mm. Corazón de tamaño conservado. Prótesis metálicas valvulares aórtica y mitral. No se observa colecciones perivalvulares ni derrame pericárdico. Linfonodos mediastínicos de tamaño normal. No se observa colecciones mediastínicas. Adenopatías cervical inferior izquierda de 16 mm, inespecífica. Esqueleto torácico sin lesiones infiltrativas. Leve menor de altura cuerpos vertebrales dorsales medios. Alambres de esternotomía continuos. Electrodos epicárdicos. Catéter yugular derecho con extremo distal en vena cava superior. Leve aumento de densidad de las partes de las blandas de la región cervical inferior izquierda, con algunas burbujas de gas, posiblemente sitio de punción.

IMPRESIÓN DIAGNÓSTICA:
Atelectasias bilaterales. Derrame pleural bilateral. Dilatación de aorta ascendente y de la arteria pulmonar.